TOMOGRAFÍA COMPUTADA DE TÓRAX

DESCRIPCIÓN DE HALLAZGOS:
Árbol tráqueo bronquial principal permeable, con secreción mucosa a nivel de la tráquea. No se observa nódulos pulmonares sospechosos. Granuloma calcificado de 2 mm en lóbulo inferior izquierdo, benigno. Derrame pleural de moderada cuantía a derecha, sin tabiques, asociado a atelectasia parcial del lóbulo inferior derecho. No observo derrame pleural a izquierda. Pericardio sin alteraciones. Corazón de tamaño normal. Grandes vasos mediastínicos trayecto y calibre normal. El tronco de la arteria pulmonar mide 29 mm. Ateromatosis aórtica y coronaria. Linfonodo paracardíaco derecho de 5 mm, sin cambios con respecto al estudio previo. No observo otros linfonodos mediastínicos mayores a 10 mm. Esqueleto torácico sin lesiones destructivas. Secuela de fracturas de 2º, 3º y 4º costillas izquierdas. Calcificaciones en glándula mamaria izquierda sin cambios. Clips quirúrgicos en hilio hepático. Nódulo tiroideo izquierdo hipodenso de 7 mm.

IMPRESIÓN:
Moderado derrame pleural derecho no complicado. Nódulo tiroideo izquierdo. Ateromatosis aortocoronaria.